Informe de TC de tórax

Descripción de hallazgos:
Tráquea y bronquios principales permeables, de calibre normal. Se identifican múltiples focos en vidrio esmerilado de morfología redondeada y de predominio periférico, mayores en lóbulo superior derecho. No se observan derrame pleural ni neumotórax. No se observa linfonodos mediastínicos mayores de 10 mm. Corazón de tamaño normal. Sin derrame pericárdico. Grandes vasos mediastínicos de trayecto y calibre normal. Calcificaciones parietales en aorta y vasos coronarios. Esqueleto torácico sin lesiones infiltrativas ni traumáticas evidentes. Cambios degenerativos de columna vertebral. Pequeña hernia hiatal por deslizamiento. Incidentalmente se identifican múltiples imágenes densas intra vesiculares compatibles con cálculos.

Impresión:
Hallazgos descritos son altamente sugerentes de neumonía por covid-19. Ateromatosis aortocoronaria. Pequeña hernia hiatal. Colelitiasis.